TC de tórax

Hallazgos:
Tronco de la arteria pulmonar adecuadamente contrastado y permeable, mide aprox. 21 mm. No se observan defectos de llene sugerentes de trombo en ramas principales ni segmentarias. Corazón aumentado de tamaño. No se observan trombos intracavitarios. Árbol tráqueo-bronquial principal permeable, con calcificaciones parietales e impactación mucosa a nivel del bronquio para el lóbulo inferior derecho y bronquios subsegmentarios de este lobulo. Algunas áreas de atenuación en vidrio esmerilado en ambos campos pulmonares de aspecto inespecífico. Imagen nodular de aprox. 8 mm en el segmento lateral del lóbulo medio. Foco de condensación lobulillar en el segmento lingular superior y segmento basal posterior del lobulo inferior derecho. Nódulo calcificado de 4 mm en el lobulo medio adyacente a la cisura menor, que probablemente corresponda a linfonodo . Numerosas opacidades centrolobulillares, algunas con configuración en “arbol en brote”, compatibles con bronquiolitis. Osteofitos de los cuerpos vertebrales con fibrosis pulmonar adyacente secundaria. No se observa derrame pleural. No se observa linfonodos mediastínicos aumentados de tamaño. Ateromatosis mixta de aorta y ramas principales. Marcapasos tricameral con electrodos en orejuela derecha, ventrículo derecho y ventrículo izquierdo.

Impresión:
Examen negativo para TEP. Nódulo pulmonar del lobulo medio, de naturaleza indeterminada. Signos sugerentes de bronquiolitis. Ateromatosis aórtica y de ramas principales. Cardiomegalia.